TC de tórax
Hallazgos: Árbol traqueal y bronquios principales permeables. Bronquiectasias cilíndricas en los lóbulos inferiores. Nódulo calcificado de 4 mm basal izquierdo, benigno. (Imagen 255) Banda parenquimatosa retráctil y pequeña calcificación en la región apical del pulmón izquierdo, de aspecto residual. Enfisema centrolobulillar y paraseptal moderado. Pulmones sin imágenes de condensación ni nódulos mayores de 5 mm. Atelectasias subsegmentarias basales. Superficies pleurales y pericardio sin alteraciones. Corazón de tamaño normal. Calcificaciones en la pared aortica. Grandes vasos mediastínicos de trayecto y calibre normales. Linfonodos mediastínicos subaórtico de 10 mm, paraaórtico derecho de 8 mm y retrocrurales de 7 mm e hiliar derecho de 11 mm. Esqueleto torácico sin lesiones traumáticas ni infiltrativas. Tiroides aumentada de tamaño, con nódulos hipodensos, el mayor de 9 mm en el lóbulo derecho y otro con calcificación de 4 mm en el lóbulo izquierdo. Hernia hiatal por deslizamiento.
Impresión: Pequeñas adenopatías mediastínicas bilaterales e hiliar derecha. Moderado enfisema pulmonar. Ateromatosis aórtica. Bocio nodular. Hernia hiatal.